Descripción de hallazgos:
Pulmones hipoinsuflados. Estudio adquirido en espiración. Vía aérea principal permeable, con algunas secreciones en el lumen de la tráquea y bronquio fuente izquierdo. Atelectasia parcial de língula y lóbulos inferiores. Leve derrame pleural bilateral. No se observa neumotórax. Grandes vasos mediastínicos permeables y de calibre conservado, con placas de ateroma mixtas en la aorta, una de ellas hipodensa de aspecto vulnerable en la aorta descendente torácica. Corazón aumentado de tamaño, con marcado crecimiento de las cavidades derechas. Leve cantidad de líquido pericárdico. Calcificaciones en arterias coronarias. Engrosamiento y calcificacion del anillo de la valvula mitral. Linfonodos mediastínicos de tamaño normal. Fracturas costales izquierdas de aspecto antiguo. Aplastamiento de cuerpos vertebrales lumbares superiores. Catéter venoso yugular derecho con extremo en vena cava superior. Algunos nódulos tiroideos calcificados.

Impresión diagnóstica:
Atelectasia parcial de língula y lóbulos inferiores. Derrame pleural bilateral. Ateromatosis cálcica aórtica y arterias coronarias, con placas de aspecto vulnerable en aorta descendente torácica. Cardiomegalia con crecimiento de cavidades derechas. Fracturas costales izquierdas de aspecto antiguo y aplastamientos vertebrales lumbares.